TOMOGRAFÍA COMPUTADA DE TÓRAX

HALLAZGOS:
Traquea y bronquios principales permeables de calibre normal. Nódulo sub pleural no adosado de 3 mm en el segmento lingular superior. Fina línea atelectásica basal posterior derecha. No observo derrame pleural. Aorta torácica de calibre normal, con placas ateromatosas mixtas en el arco y la porción descendente, estenosis de aspecto significativa del origen de la arteria vertebral izquierda, eventual estudio dirigido. Corazón de tamaño normal. No observo engrosamiento pericárdico ni calcificaciones a este nivel. Esófago torácico de aspecto habitual. No observo adenopatías mediastínicas.

IMPRESIÓN:
Pequeño nódulo pulmonar de aspecto tomográfico indeterminado. Ateromatosis del arco aórtico, estenosis significativa del origen de la vertebral izquierda.